Hallazgos:
Examen técnicamente adecuado, con buena opacificación de la arteria pulmonar y sus ramas. No se observan defectos de llene en el árbol arterial pulmonar compatibles con trombos. Tronco de la arteria pulmonar de 27 mm de diámetro. Cámaras cardiacas de tamaño conservado, con relación VD/VI < 1. Grandes vasos mediastínicos sin alteraciones. No se observan linfonodos mediastínicos aumentados de tamaño. Leve derrame pleural derecho y moderado a izquierda. Pericardio sin alteraciones. Árbol traqueo-bronquial principal permeable. Pulmones hipoinsuflado. Condensación -atelectasia pasiva de ambos lóbulos inferiores. Leves opacidades de vidrio esmerilado en ambos lóbulos superiores probablemente debido a hipoinsuflación. No se identifican nódulos mayores de 5 mm de diámetro Esqueleto torácico sin traumáticas ni destructivas.

Impresión diagnóstica:
Examen sin evidencias de tromboembolismo pulmonar. Derrame pleural bilateral, mayor a izquierda, con condensación -atelectasia pasiva de ambos lóbulos inferiores.